DESCRIPCIÓN DE HALLAZGOS: Árbol traqueo-bronquial principal permeable. Engrosamiento difuso leve de las paredes bronquiales. No se observa focos de condensación ni nódulos pulmonares de aspecto sospechoso. Pleura y pericardio sin alteraciones. Aorta torácica de calibre normal. No se observa calcificaciones en la aorta ascendente ni en las porciones visibles de las arterias subclavias. Dilatación del tronco de la arteria pulmonar, mide 33 mm. Corazón de tamaño aumentado con dilatación de la aurícula izquierda y calcificación en válvula mitral. Linfonodos mediastínicos es de tamaño normal. No se observan lesiones óseas de aspecto agresivo. Estrecho contacto entre el pericardio anterior y la tabla interna del esternón en el cuerpo distal. Pequeña calcificación gruesa hepática derecha.
IMPRESIÓN DIAGNÓSTICA: Dilatación de la aurícula izquierda. Dilatación del tronco de la arteria pulmonar.